Tomografía computada de tórax
Descripción de hallazgos: Examen técnicamente adecuado, con buena opacificación de la arteria pulmonar y sus ramas. No se observan defectos de llene en el árbol arterial pulmonar compatibles con trombos. Tronco de la arteria pulmonar de 27 mm de diámetro. Cámaras cardiacas de tamaño conservado, con relación VD/VI < 1. Adenopatías paratraqueales superior e inferior derechas, subaorticas, paraaorticas y subcarinales, sin cambios. Superficies pleurales y pericardio sin alteraciones. Árbol traqueo-bronquial principal permeable. Múltiples masas y nódulos pulmonares bilaterales compatibles con metástasis, sin cambios. Múltiples focos de vidrio esmerilado asociado a engrosamiento septal, sin cambios. Lesion osteolítica de aspecto agresivo del arco posterior de la octava costilla derecha, asociada a una masa de partes blandas, sin cambios.
Impresión diagnóstica: Examen sin evidencias de tromboembolismo pulmonar. Múltiples nódulos y masas pulmonares bilaterales, compatibles con metástasis. Focos parenquimatosos pulmonares bilaterales y difusos, sin cambios Múltiples Adenopatías mediastínicas e hiliares.